Hallazgos: Arbol tráqueo bronquial permeable. Pulmones sin imágenes de condensación ni nódulos mayores de 4 mm. Escasas imágenes de enfisema centrolobulillar bilateral. Bandas atelectásicas en el segmento anterior del lóbulo superior izquierdo. Superficies pleurales y pericardio sin alteraciones. Corazón de tamaño normal. Grandes vasos mediastínicos de calibre y trayecto normales. No se observan linfonodos mediastínicos aumentados de tamaño. Pequeñas imágenes nodulares tiroideas hipodensas de hasta 4 mm.
Impresión: Examen sin evidencias de diseminación intratorácica de enfermedad de base. Leve enfisema pulmonar.